Tomografía computada de tórax

Hallazgos:
Vía aérea principal permeable. Engrosamiento bilateral de las paredes bronquiales, algunas secreciones en el lúmen de la tráquea y fenómenos de impactación mucosa de la vía aérea distal, especialmente en lóbulos inferiores. No se observa focos de condensación. Nódulo pulmonar de 3 mm en segmento basal posterior del lóbulo inferior izquierdo. Opacidades pulmonares en las regiones mediales y apicales de los lóbulos superiores, asociadas a bandas parenquimatosas densas, bronquiectasias por tracción y signos de disminución de volumen. Material de sutura en la periferia del lóbulo superior derecho, el que se encuentra disminuido de volumen. No se observa derrame pleural. Grandes vasos mediastínicos de trayecto y calibre conservados. Corazón de tamaño normal. Linfonodos mediastínicos de tamaño normal.

Impresión diagnóstica:
Cambios de aspecto post actínico apicales bilaterales. Pequeño nódulo pulmonar del LII de naturaleza indeterminada. Algunos signos de enfermedad de la vía aérea.